TC de tórax

Hallazgos:
Tráquea y bronquios principales permeables. Se evidencia progresión de las áreas de fibrosis en ambos pulmones descritas previamente, caracterizadas por bronquiectasias y bronquiolectasias por tracción, algunas áreas de panalización en base pulmonar izquierda y focos de vidrio esmerilado; las áreas de de fibrosis presentan predominio periférico con gradiente ápico-basal. Ha aparecido un pequeño foco condensación periférico en el segmento anterior del lóbulo superior izquierdo. Los dos pequeños nódulos descritos en el lóbulo medio no presentan cambios significativos. No han aparecido otros nódulos. Superficies pleurales y pericardio sin alteraciones. Corazón de tamaño normal. Calcificación pericárdica anterior sin cambios. El tronco arteria pulmonar mide 29 mm. Grandes vasos mediastínicos de calibre conservado. Linfonodos mediastínicos e hiliares levemente aumentados de tamaño, sin cambios significativos. Esqueleto torácico sin lesiones óseas de aspecto agresivo. Tornillo en cabeza humeral derecha. Pequeña hernia hiatal por deslizamiento.

Impresión:
Progresión de enfermedad intersticial pulmonar difusa fibrosante, con patrón de UIP. Aparición de un pequeño foco de condensación en el lóbulo superior izquierdo, que puede ser de origen inflamatorio o estar en el contexto de su enfermedad. Se sugiere controlar.